Informe de TC de tórax

Hallazgos:
Vía aérea principal permeable. No se observa focos de condensación ni nódulos pulmonares. Banda atelectásica basal izquierda. No se observa derrame pleural ni nódulos pleurales. Grandes vasos mediastínicos permeables y de calibre normal. Corazón de tamaño normal, no se observa derrame pericárdico. No se observa adenopatías mediastínicas ni hiliares. Adenopatías axilares derechas de 36 mm, con centro de menor densidad. Masa sólida con áreas hipodensas en el tejido adiposo subcutáneo de la región dorsal lateral derecha, a la altura del vértice de la escápula, mide 62 mm en su eje mayor en el plano axial, aparentemente invade el plano muscular subyacente y hacia superficial alcanza el plano cutáneo. Reservorio en región nos pectoral derecha, con extremo de catéter en vena cava superior. No se observa lesiones óseas destructivas.

Impresión:
Adenopatías axilares derechas y masa sólida subcutánea dorsal derecha, de aspecto neoplásico.